Tomografía computada de tórax
Descripción de hallazgos: Arbol traqueo-bronquial principal permeable. Pulmones adecuadamente insuflados, sin imágenes de condensación. Nódulo en vidrio esmerilado del segmento basal ántero-medial del lóbulo inferior izquierdo que mide 9 mm, nódulo en vidrio esmerilado en el segmento inferior lingular que mide 6 mm y nódulo en vidrio esmerilado en el segmento basal posterior izquierdo que mide 5 mm. Nódulo sólido adosado a superficie pleural 7 en el segmento basal posterior derecho. Superficies pleurales y pericárdico sin alteraciones. Corazón de tamaño normal. Grandes vasos mediastínicos de trayecto y calibre normales. El tronco de la arteria pulmonar mide 26 mm. No se observan linfonodos mediastínicos aumentados de tamaño. Esqueleto torácico sin lesiones.
Impresión: Pequeños nódulos en vidrio esmerilado de naturaleza indeterminada. Controlar Nódulo sólido de base pleural del segmento basal posterior derecho con aspecto de linfonodo intrapulmonar.